Tomografía computada de tórax

Hallazgos:
Árbol tráqueo-bronquial principal permeable. Grandes vasos mediastínicos de trayecto y calibre normal. Pulmones bien insuflados, sin sombras de condensación. No se observa derrame pleural. Los nódulos pulmonares bilaterales han aumentado de tamaño, la mayoría a más del doble de su tamaño. No se observa linfonodos mediastínicos aumentados de tamaño. Corazón de tamaño normal. Cateter de quimioterapia con su extremo distal en vena cava superior.

Impresión diagnóstica:
Aumento de tamaño de los nódulos pulmonares.